Informe de TC de tórax

Descripción de hallazgos:
No se observan defectos de llene en el árbol arterial pulmonar compatibles con trombos. Tronco de la arteria pulmonar de 20 mm de diámetro. Cámaras cardiacas de tamaño conservado, con relación VD/VI < 1. Grandes vasos mediastínicos sin alteraciones. En particular no se reconocen flaps de disección en la aorta o hematoma intramural. No se observan linfonodos mediastínicos aumentados de tamaño. Superficies pleurales y pericardio sin alteraciones. Árbol traqueo-bronquial principal permeable. Pulmones sin imágenes de condensación ni nódulos sospechosos. Áreas de retículo subpleural en zonas declives de ambos hemitórax. Esqueleto torácico sin lesiones. Hígado de forma, tamaño y densidad normales. Lesiones de aspecto quístico de hasta 15 mm en el lóbulo derecho.

Impresión:
AngioTc de tórax sin hallazgos de significado patológico. Quistes hepáticos de aspecto simple.